HALLAZGOS: Árbol traqueo bronquial principal permeable. No se observa focos de condensación. No se identifican nódulos de aspecto sospechoso, mayores a 4 mm. No se observa derrame pleural. Corazón de tamaño normal. Pericardio sin alteraciones. Grandes vasos mediastínicos de trayecto y calibre conservado. No se observan linfonodos mayores a 10 mm. No se observa lesiones traumáticas ni destructivas en el esqueleto óseo torácico.
IMPRESIÓN: Examen sin evidencias de diseminación intratóracica de primario conocido.